INFORME DE TC DE TÓRAX
HALLAZGOS: Árbol traqueo-bronquial principal permeable. Leve engrosamiento bronquial difuso. No se observa imágenes de condensación. Nódulos pulmonares sólidos bilaterales de hasta 6 mm, sin variaciones significativas de tamaño. No han aparecido nuevos nódulos. Nódulos pulmonares calcificados bilaterales de hasta 2 mm, benignos, sin cambios. Cambios fibróticos focales en la periferia del lóbulo medio, sin variaciones. Superficies pleurales sin alteraciones. Corazón de tamaño normal. Pericardio sin alteraciones. Grandes vasos mediastínicos de trayecto y calibre normales. No se observa linfonodos mediastínicos mayores de 10 mm. Esqueleto torácico sin lesiones traumáticas ni destructivas evidentes.
IMPRESIÓN DIAGNÓSTICA: Nódulos pulmonares bilaterales de naturaleza indeterminada, sin cambios respecto a estudio previo.